TC de tórax

Hallazgos:
Tráquea y bronquios permeables. Engrosamiento bronquial bilateral. Enfisema centrolobulillar y paraseptal mayor en los lóbulos superiores. En el segmento lateral del lóbulo inferior izquierdo se observa una masa redondeada de 4,1 cm de diámetro, de contornos bien delimitados, con aspecto heterogéneo y extensas áreas con densidad en rango adiposo (- 67 UH). Finas opacidades lineales basales posteriores bilaterales de aspecto atelectásico. Superficies pleurales normales. Grandes vasos de trayecto y calibre normal. Placas calcificadas en aorta, vasos supraaórticos y arterias coronarias. Corazón de tamaño normal. Linfonodos mediastínicos menores de 10 mm. En el lóbulo tiroideo derecho se observan formaciones nodulares, la mejor definida de 9 mm.

Impresión:
Enfisema pulmonar. Masa en el lóbulo inferior izquierdo con características de una hamartoma. Ateroesclerosis aórtica y de arterias coronarias. Nódulos tiroideos derechos.